Descripción de hallazgos:
Árbol traqueo bronquial principal permeables. Moderado engrosamiento bronquial bilateral. Opacidad focal en vidrio esmerilado en el lóbulo superior derecho de 7 mm. Opacidades nodulares derechas en el lóbulo medio de aspecto benigno. Nódulos izquierdos sin cambios al comparar con examen del año 2007. Pequeños nódulos calcificados. Bandas atelectásicas en el lóbulo medio y língula. Grandes vasos mediastínicos de calibre y trayecto normal. No se observan linfonodos mediastínicos aumentado de tamaño. Corazón de tamaño normal. Superficies pleurales y pericárdica sin alteraciones. No se observa derrame pleural. Esqueleto torácico sin alteraciones.

Impresión:
Signos inflamatorios bronquiales. Nódulos pulmonares izquierdos sin cambios. Opacidad focal en vidrio esmerilado en el LSD de naturaleza indeterminada.